TC de tórax

Descripción de hallazgos:
Tráquea y bronquios principales permeables. Leve engrosamiento bronquial difuso. No se identifican imágenes de condensación ni nódulos pulmonares mayores de 5 mm. Finas bandas atelectásicas bibasales. Grandes vasos mediastínicos calibre y trayecto normales. Escasas calcificaciones en el plano valvular aórtico. Pericardio sin alteraciones. Mínimo derrame pleural laminar derecho. Corazón de tamaño normal. No se identifican linfonodos mediastínicos aumentado de tamaño. Pequeños linfonodos paracardíacos de hasta 3 mm, inespecíficos. Esqueleto torácico sin lesiones de aspecto destructivo ni infiltrativo evidentes. Cambios degenerativos en columna dorsal.

Impresión:
Derrame pleural laminar derecho.